INFORME DE TC DE TÓRAX

HALLAZGOS:
Árbol tráqueo-bronquial principal permeable. Grandes vasos mediastínicos de trayecto y calibre normal. Calcificaciones parietales de la aorta. Dos nódulos calcificados de 2 mm en lóbulo inferior izquierdo sin cambios respecto a TC previo. Nódulos calcificado de 2,5 mm en segmento posterior del lóbulo superior derecho. Nódulo de 2.5 mm de diámetro en segmento posterior de lóbulo superior derecho. Pulmones bien insuflados, sin sombras de condensación. No se observa derrame pleural. No se observa linfonodos mediastínicos aumentados de tamaño. Corazón de tamaño normal.

IMPRESIÓN:
Nódulos calcificados en segmentos descritos de características benignas Nódulo en segmento posterior del lóbulo superior derecho de naturaleza indeterminada sin cambios respecto a examen previo.